TC de tórax
Hallazgos: Árbol traqueo bronquial principal permeable. Tapones mucosos de la vía aérea periférica de la língula. Pulmones sin imágenes condensación. Leve enfisema paraseptal y trazas de enfisema centrolobulillar. Imagen multiquística subpleural en el segmento apicoposterior de lóbulo superior izquierdo de 16 mm, algunos de los quistes presentan paredes engrosadas. No se observa derrame pleural. Superficies pleurales y pericardio sin lesiones. Corazón de tamaño normal. Grandes vasos mediastínicos son de calibre conservado. Placas calcificadas en aorta ascendente, arco aórtico, aorta descendente, vasos supraorticos y arterias coronarias. Linfonodos mediastínicos son de tamaño normal. Esqueleto torácico sin lesiones infiltrativas. Espondilosis de cuerpos vertebrales torácicos y leve disminución de altura la plataforma superior del cuerpo vertebral T9. Pequeña hernia hiatal por deslizamiento.
Impresión diagnóstica: Lesión pulmonar multiquística apical izquierda de naturaleza indeterminada. Se sugiere controlar. Enfisema pulmonar leve. Ateromatosis aortocoronaria. Hernia hiatal.